TOMOGRAFÍA COMPUTADA DE TÓRAX
DESCRIPCIÓN DE HALLAZGOS: Árbol tráqueo-bronquial principal permeable. Grandes vasos mediastínicos de trayecto y calibre normal. Pulmones bien insuflados, sin imágenes de condensación. Finas bandas atelectásicas bibasales. Nódulo calcificado menor de 5 mm en el segmento apical del lóbulo superior derecho, de aspecto benigno. Nódulo sólido no calcificado de 3 mm en el segmento posterior del LSD. No se observa derrame pleural. No se observa linfonodos mediastínicos aumentados de tamaño. Corazón de tamaño normal. Esófago con contenido.
IMPRESIÓN DIAGNÓSTICA: Nódulo del segmento posterior del lóbulo superior derecho de naturaleza indeterminada.